Tomografía computada de tórax
Hallazgos: Tráquea y árbol bronquial principal permeable. Se mantiene la ocupación por contenido hipodenso de un bronquio subsegmentario basal posterior izquierdo, sin variación significativa. Los pequeños nódulos pulmonares visibles en examen previo, todos menores de 4 mm, no han variado en tamaño. No observo nuevos nódulos. No se identifican focos de condensación. Superficies pleurales y pericardio sin alteraciones. Corazón de tamaño normal. Grandes vasos mediastínicos de trayecto y calibre conservados. El tronco de la arteria pulmonar mide de 18 mm. Mínima calcificación parietal en el arco aórtico y en región sinusal. Linfonodos mediastínicos menores de 10 mm. Linfonodo hiliar derecho de 9 mm, sin cambios. No se observan lesiones óseas agresivas en esqueleto torácico.
Impresión: Pequeños nódulos pulmonares estables. Ateromatosis aórtica.